Informe de TC de tórax

Hallazgos:
Árbol traqueo bronquial principal permeable. Pequeño traqueocele lateral derecho de 3 mm. Han aumentado el tamaño las lesiones pulmonares y pleurales bilaterales, por ejemplo una del lóbulo superior derecho que medía 32 mm, actualmente mide 48 mm. y otra del LSI de 30 mm mide 34 mm. Se ha hecho visible un nódulo del LSI que no estaba presente previamente, de 7 mm. Adenopatía mediastínica de mayor tamaño, mide 62 mm y medía 56 mm en el mismo eje. Adenopatías paracardiacas también de leve mayor tamaño. No se observan focos de condensación. Leve derrame pleural derecho, sin cambios. Corazón de tamaño normal. Grandes vasos mediastínicos de calibre normal. Mínimo derrame pericárdico. La lesión de la pared torácica que incluye el tercer arco costal, también de mayor tamaño que en examen previo.

Impresión diagnóstica:
Lesiones metastásicas pulmonares y pleurales de mayor tamaño que en examen previo. Aumento de tamaño de adenopatía mediastínica y paracardiacas Aumento de tamaño de la lesión de pared torácica izquierda. Resto sin cambios significativos.